Descripción de hallazgos:
Derrame pleural bilateral moderado a severo, sin realce significativo de las hojas pleurales, drenaje percutáneo tipo pig tail ingresando por espacio intercostal inferior a izquierda, con su extremo distal adyacente a aorta torácica descendente, No observo áreas hiperdensas de derrame pleural. Atelectasia pasiva de ambos lóbulos inferiores. Arbol tráqueo bronquial principal permeable. Bronquial traqueal para el lóbulo superior derecho, permeable. Arteria pulmonar permeable. Aorta torácica de calibre normal. Corazón de tamaño normal. No hay derrame pericárdico. Esófago torácico dilatado, con una sonda enteral en su interior.

Impresión diagnóstica:
Derrame pleural bilateral moderado a severo, drenaje percutáneo a izquierda. Bronquio traqueal para LSD.